Hallazgos: Árbol traqueo-bronquial principal permeable. Tubo endotraqueal a 44 mm de la carina. Impactación mucosa bronquial de nivel segmentario distal en ambos lóbulos inferiores. Disminución de densidad de las opacidades pulmonares, principalmente en los lóbulos superiores, conservando similar distribución y extensión. Disminución de condensación atelectasica en segmentos basales de lóbulos inferiores. Corazón de tamaño normal. Calcificaciones en vasos coronarios. Se mantiene dilatación de la aorta torácica ascendente hasta 45 mm de diámetro, y del tronco de la arteria pulmonar hasta 33 mm. Persiste mínimo derrame pleural bilateral. No se observa neumotórax. Pericardio sin alteraciones.No observo linfonodos mediastínicos mayores a 10 mm de diámetro. Sonda enteral con extremo distal en estómago. Vías venosa centrales yugular derecha y de inserción periférica izquierda con extremos distales en vena cava superior e innominada respectivamente, sin cambios de posición.
Impresión: Neumonía multifocal con disminución de densidad y extensión de las opacidades pulmonares. Impactación mucosa bronquial en lóbulos inferiores.